Hallazgos: Árbol traqueo-bronquial principal permeable. Foco de condensación del segmento lateral del lóbulo medio y de todo el lóbulo inferior derecho. Extenso vidrio esmerilado en ambos pulmonares, de distribución parcheada. Atelectasia parcial del lóbulo inferior izquierdo. Moderado derrame pleural bilateral. Moderado derrame pericárdico En el mediastino anterior se observa una gran masa de 10, 6 x 7.7 x 10 cms en sus diámetros transverso antero posterior y longitudinal respectivamente, que realza en forma periférica, de centro hipodenso. Esta masa desplaza estructuras adyacentes y no impresiona infiltrar tejido circundante. Se asocia a conglomerado de adenopatías mediastínicas de similares características, que alcanzan a configurar una masa paratraqueal y subcarinal de 7,2 x 5,4 cms, la que estenosa ambas ramas de la arteria pulmonar, sin evidenciarse infiltración. Corazón de tamaño normal. Grandes vasos mediastínicos de trayecto y calibre normales. La aorta ascendete mide 3 cms y el tronco de la arteria pulmonar mide 3.1 cms. Esqueleto torácico sin lesiones traumáticas ni infiltrativas evidentes.
Impresión diagnóstica: Extensa masa intratorácica comprometiendo pulmón derecho y mediastino, con gran conglomerado de adenopatías mediastínicas, que engloban los vasos mediastínicos. Considerar dentro de los diagnósticos un origen neoplasico pulmonar con diseminación mediastínica como primera posiblidad, parece menos posible síndrome linfoproliferativo u origen tímico. Focos de condensación del lóbulo medio e inferior derechos. Atelectasia basal izquierda. Moderado derrame pleural bilateral. Moderado derrame pericárdico. Leve dilatación del tronco de la arteria pulmonar, secundario a obstrucción extraluminal por conglomerado de adenopatías.